TOMOGRAFÍA COMPUTADA DE TÓRAX
HALLAZGOS: Artefacto de movimiento más evidente hacia las bases, que limita la evaluación del examen. Tráquea y bronquios principales permeables. Tubo endotraqueal a 15 milímetros de la carina. No se identifican imágenes de condensación ni nódulos. Atelectasias subsegmentarias bibasales. Superficies pleurales y pericardio sin alteraciones. No se observa derrame pleural. Corazón de tamaño normal. Grandes vasos mediastínicos de trayecto conservado. No se observan linfonodos mediastínicos aumentados de tamaño. Esqueleto torácico sin lesiones traumáticas ni destructivas. Implantes mamarios, con irregularidad de la superficie del izquierdo. Signos de gastrectomía parcial.
IMPRESIÓN DIAGNÓSTICA: Examen sin hallazgos significativos.